Tomografía computada de tórax

Descripción de hallazgos:
Árbol traqueobronquial principal permeable. Tubo endotraqueal con extremo distal 17 mm de la carina, en situación baja. No se observan imágenes de condensación ni nódulos sospechosos. Atelectasias de los segmentos basales posterior y lateral de ambos lóbulos inferiores. Superficies pleurales y pericardio sin alteraciones. No se observa derrame pleural. Corazón tamaño normal. No se identifica derrame pericárdico. Grandes vasos mediastínicos de calibre trayecto normales. Catéter venoso central yugular derecho con el extremo distal en la unión cavoatrial. No se observan linfonodos mediastínicos ni hiliares aumentados de tamaño. Esqueleto torácico sin lesiones de aspecto agresivo.

Impresión diagnóstica:
Tubo endotraqueal en situación baja. Atelectasias bibasales. Examen sin otros hallazgos patológicos.